TC de tórax
Hallazgos: Vía aérea principal permeable. No se observa focos de condensación. Incontables nódulos pulmonares de distribución al azar, de distintos tamaños, predominando en los lóbulos inferiores, varían entre 1 y 10 mm, algunos pequeños calcificados. No se observa derrame pleural ni nódulos en la superficie pleural. Leve enfisema pulmonar paraseptal. Grandes vasos mediastínicos permeables y de calibre normal. Placas de ateroma parcialmente calcificadas parietales aórticas. Corazón de tamaño normal. Calcificaciones en arterias coronarias. No se observa derrame pericárdico. No se visualiza la glándula tiroides. En el lecho tiroideo, comprometiendo el plano muscular cervical anterior derecho, se observa un nódulo sólido bien delimitado que realza con el contraste, mide aproximadamente 21 mm. Pequeños linfonodos en las regiones visibles de la región submandibular. No se observa adenopatías mediastínicas ni axilares. Esqueleto torácico sin lesiones infiltrativas.
Impresión: Nódulos pulmonares bilaterales compatibles con implantes secundarios. Nódulo sólido en el lecho tiroideo, de aspecto neoplásico. Leve enfisema pulmonar. Ateromatosis aortocoronaria.